Descripción de hallazgos: Árbol traqueo-bronquial principal permeable. No se observan focos de condensación, opacidades en vidrio esmerilado ni nódulos pulmonares mayores de 5 mm. Finas bandas atelectásicas subsegmentarias basales izquierdas. Tenues opacidades reticulares en los aspectos posteriores de ambos lóbulos inferiores, que puede estar en contexto de hipoventilación. Leve engrosamiento pleuroparenquimatoso apical bilateral. Superficies pleurales y pericardio sin alteraciones. Corazón de tamaño normal. Extensas calcificaciones en las arterias coronarias. El tronco de la arteria pulmonar mide 34 mm. El resto de los grandes vasos mediastínicos son de trayecto y calibre normales. Ateromatosis calcificada de vasos supraaórticos, del arco aórtico y aorta descendente. No se observan linfonodos mediastínicos aumentados de tamaño. Esqueleto torácico sin lesiones de aspecto agresivo. Marcados cambios degenerativos de la columna cérvico - dorso - lumbar, con anquilosis de C5- C6.
Impresión: Examen sin evidencia de neumonía. Dilatación del tronco de la arteria pulmonar. Ateromatosis aortocoronaria y de vasos supraaórticos. Anquilosis de los cuerpos vertebrales C5-C6.